TC de tórax

Hallazgos:
Examen con artefactos de movimiento. Árbol tráqueo-bronquial principal permeable. Grandes vasos mediastínicos de trayecto y calibre normal. Leve aumento de grosor del intersticio axial peribroncovascular y periférico. Imagen aislada de enfisema paraseptal en el lobulo inferior izquierdo. Pequeños nódulos pulmonares calcificados bilaterales. . Corazón aumentado de tamaño, principalmente de cámaras cardiacas izquierdas, con válvula protésica mitral. Escasas calcificaciones pericárdicas. Linfonodos mediastinicos discretamente aumentados de tamaño. Asas de alambre en relación a esternotomía media. MPRESIÓN TOMOGRAFICA: Leves signos de congestión pulmonar. Nódulos pulmonares calcificados. Prótesis valvular mitral.